Descripción de hallazgos: Árbol traqueobronquial principal permeable. Pulmones sin imágenes de condensación ni nódulos mayores de 4 mm. Superficies pleurales y pericardio sin alteraciones. Corazón de tamaño normal. Grandes vasos mediastínicos de trayecto y calibre normales. No se observan linfonodos mediastínicos ni filiares mayores de 10 mm. Pequeño foco esclerótico en cuerpo vertebral T3 de aspecto no agresivo.
Impresión: Examen sin hallazgos significativos.